Tomografía computada de tórax
Hallazgos: Traquea y bronquios permeables, de calibre conservado. Derrame pleural bilateral moderado, asociado a condensación y disminución de volumen en los lóbulos inferiores. Engrosamiento septal bilateral evidente en las regiones medias y superiores de ambos campos pulmonares, con aspecto de edema pulmonar. Corazón levemente aumentado de tamaño. Linfonodos hiliares y mediastínicos de tamaño normal. Sonda enteral avanzada al abdomen.
Impresión diagnóstica: Derrame pleural bilateral. Condensación y atelectasia en los lóbulos inferiores. Signos de edema pulmonar. Cardiomegalia.